TC de tórax

Hallazgos:
Vía aérea principal permeable. Bronquiectasias cilíndricas en el lóbulo inferior izquierdo. Atelectasia parcial, con bronquiectasias, bandas parenquimatosas y retracción pleural del lóbulo superior derecho y, en menor medida, del lóbulo medio. No se observa focos de condensación. Opacidad pulmonar focal espiculada de aproximadamente 33 en su eje mayor en el plano axial en el segmento superior del lóbulo inferior derecho, que determina retracción bronquiolar. Nódulo en vidrio esmerilado en el segmento apicoposterior de lóbulo superior izquierdo de 7 mm (imagen 84). Nódulos pulmonares sólidos de 6 mm en el segmento basal lateral del lóbulo inferior izquierdo (imagen 270) y de 4 mm en el segmento anterior de lóbulo superior izquierdo (imagen 129). No se observa derrame pleural. Tronco arterial pulmonar de calibre conservado. Aorta torácica permeable. Dilatación sacular focal en el arco aórtico de 6 mm. Placas de ateroma parcialmente calcificadas parietales aórticas y en troncos supraaórticos, algunas hipodensas y de superficie irregular en la aorta descendente. Oclusión completa por contenido hipodenso calcificaciones de la arteria subclavia derecha. Corazón de tamaño conservado. Calcificaciones coronarias y en el anillo mitral. No se observa derrame pericárdico. Hernia hiatal por deslizamiento, con fondo gástrico ascendido del tórax. No se observa linfonodos mediastínicos mayores de 10 mm. Signos de mastectomía derecha. Esqueleto torácico sin lesiones infiltrativas. Secuelas de fracturas costales anteriores derechas. Alteración de la densidad ósea de escápula, clavícula y arcos costales superiores a derecha, así como de la porción derecha del esternón. Leve aumento de volumen de partes blandas de la articulación esternoclavicular derecha. Calcificación gruesa de las partes blandas preesternales a nivel del manubrio, de 13 mm. Nódulos tiroideos hipodensos bilaterales, el mayor a izquierda de 18 mm, con una calcificación. Imágenes hipodensas de aspecto quístico en el hígado y en el bazo. Engrosamiento difuso de la glándula suprarrenal izquierda.

Impresión:
Cambios de aspecto post actínico en lóbulo superior derecho y lóbulo medio. Opacidad pulmonar focal del lóbulo inferior derecho, que puede ser de origen neoplásico. Nódulos pulmonares subsólido y sólidos izquierdos, de naturaleza indeterminada. Ateromatosis aortocoronaria, con oclusión de arteria subclavia derecha y placas de aspecto vulnerable en aorta descendente. Pequeño aneurisma del arco aórtico. Nódulos tiroideos. Hernia hiatal. Bronquiectasias en lóbulo inferior izquierdo.